Informe de TC de tórax

Antecedentes:
TVP bilateral.

Descripción de hallazgos:
Adecuado contraste de la arteria pulmonar y sus ramas. No se identifica defectos de llene sugerentes de trombos. Tronco de la arteria pulmonar de calibre aumentado, mide 34 mm. Aorta torácica permeable y de calibre conservado, con algunas placas de ateroma parcialmente calcificadas. Corazón de tamaño normal, no se observa derrame pericárdico. No se observa adenopatías. Bandas atelectásicas bibasales. Vía aérea principal permeable, con algunas secreciones en la carina. No se observa condensaciones ni nódulos de aspecto sospechoso. Esqueleto torácico sin lesiones traumáticas o destructivas.

Impresión:
Sin evidencia de tromboembolismo pulmonar. Dilatación del tronco de la arteria pulmonar. Bandas atelectásicas bibasales. Ateromatosis aórtica.